TOMOGRAFÍA COMPUTADA DE TÓRAX
HALLAZGOS: Adecuado contraste de la arteria pulmonar, sin identificarse imágenes sugerentes de trombos. Tronco de la arteria pulmonar de calibre normal. Corazón aumentado de tamaño a expensas de las aurículas. Aumento de grosor de las paredes del VI. No se observa derrame pericárdico. Aorta torácica de calibre conservado, con escasas calcificaciones parietales. No se observa linfonodos mediastínicos mayores de 10 mm. No se observa derrame pleural. Placas pleurales calcificadas en los lóbulos inferiores. Vía aérea principal permeable. Bronquiectasias cilíndricas bilaterales en todos los lóbulos pulmonares, con mayor compromiso de los lóbulos superior derecho y medio, con tapones mucosos. No se observa focos de condensación ni nódulos pulmonares sospechosos. Atelectasia parcial del lóbulo medio y atelectasias periférica en lóbulo medio y língula asociadas a algunos nódulos centrolobulillares en segmento posterior del lóbulo superior derecho, en língula y lóbulo medio. Esqueleto torácico sin lesiones traumáticas o infiltrativas. Pequeños nódulos hipodensos tiroideos bilaterales.
IMPRESIÓN DIAGNÓSTICA: Sin evidencias de tromboembolismo pulmonar. Bronquiectasias bilaterales y signos inflamatorios bronquiales en lóbulo medio, língula y lóbulo superior derecho. Cardiomegalia, con dilatación biauricular. Hipertrofia ventricular izquierda. Ateromatosis aórtica.